Tomografía computada de tórax

Hallazgos:
Árbol traqueo-bronquial principal permeable. Pulmones adecuadamente insuflados, sin imágenes de condensación ni nódulos. Engrosamiento intersticial bibasal, asociado a bandas atelectásicas de predominio posterior. Superficies pleurales y pericardio sin alteraciones. Cavidades cardiacas de tamaño conservado. Leve cantidad de líquido pericárdico. Grandes vasos mediastínicos de trayecto y calibre normales. La aorta ascendente mide 25 mm y el tronco de la arteria pulmonar mide 22 mm Adenopatía paratraqueal inferior derecha de 13 mm. Esqueleto torácico sin lesiones traumáticas ni infiltrativas evidentes.

Impresión:
Bandas atelectásicas bibasales posteriores. Adenopatía paratraqueal inferiro derecha. Leve cantidad de líquido pericárdico. Aumento de tamaño de cavidades cardiacas. En caso de persistir duda diagnóstica se sugiere complementar con RM cardiaca.